TC de tórax
Antecedentes: EPOC, nódulos pulmonares. Se compara con examen de agosto de 2015.
Descripción de hallazgos: Examen limitado por artefacto de movimiento respiratorio y adquisición en espiración. Vía aérea central permeable. Engrosamiento bilateral de las paredes bronquiales, especialmente en los lóbulos inferiores, donde se observa algunas dilataciones bronquiales y fenómenos de impactación mucosa en los bronquios periféricos. Estos hallazgos se acompañan de disminución de densidad del parénquima pulmonar, con menor número de estructuras vasculares en las regiones hipodensas, especialmente en los lóbulos inferiores. No se observa focos de condensación ni derrame pleural. Pequeños nódulos pulmonares bilaterales menores de 5 mm, que no han variado significativamente respecto a examen previo. Nódulo poligonal paracisural derecho, sin cambios, posiblemente corresponda a linfonodo intrapulmonar. Grandes vasos mediastínicos permeables y de calibre normal. Corazón de tamaño conservado. Calcificaciones del anillo mitral, de la pared de la aorta y las arterias coronarias. No se observa derrame pericárdico. Linfonodos mediastínicos de tamaño normal. Pequeños nódulos hipodensos tiroideos bilaterales. Esqueleto torácico sin lesiones destructivas. Algunos linfonodos retroperitoneales menores de 10 mm, asociadas a leve aumento de la densidad del tejido adiposo adyacente, hallazgo inespecífico.
Impresión diagnóstica: Examen sin variaciones significativas respecto estudio previo.